Hallazgos:
Árbol traqueo-bronquial principal permeable. Foco de condensación en el segmento superior del lóbulo inferior izquierdo. Engrosamiento septal liso en ambos campos pulmonares de predominio hacia los lóbulos superiores, con opacidades parcheadas en vidrio esmerilado centrales en los lóbulos superior e inferior derechos. Leve enfisema centrolobulillar. Moderado derrame pleural bilateral, loculado a izquierda. Pericardio sin alteraciones. Corazón de tamaño aumentado, principalmente a expensas de dilatación del VI, mayor en la región apical. El tronco de la arteria pulmonar mide 33 mm. Placas ateromatosas calcificadas aórticas, destacando en el istmo de la aorta una dilatación sacular de 37 mm de diámetro mayor, de contornos irregulares, con placas ateromatosas ulceradas, que presenta hacia posterior una pequeña saliente de perfil de 7 mm que se llena con el medio de contraste y discreta hiperdensidad del tejido que la rodea. Calcificación en el origen de los vasos supraaórticos y arterias coronarias. No se observa representación de las venas braquiocefálicas ni yugular interna a izquierda y hay desarrollo algunas colaterales venosas en la pared torácica a izquierda, junto con signos de edema del tejido adiposo subcutáneo de la región axilar ipsilateral. Linfonodos mediastínicos aumentados de tamaño de hasta 11 mm en el grupo para-aórtico. Fractura del tercio superior del cuerpo esternal, con algunos signos de consolidación en evolución. El resto del esqueleto torácico sin lesiones infiltrativas evidentes. Dispositivo marcapasos sobre músculo pectoral mayor izquierdo y cables con extremos distales de la aurícula y ventrículo derechos.

Impresión:
Signos de edema pulmonar. Moderado derrame pleural bilateral, con signos de loculación a izquierda. Pequeño foco de condensación del lóbulo inferior izquierdo. Aneurisma sacular del istmo aórtico, con algunos signos de rotura no reciente contenida. Adenopatías mediastínicas. Leve enfisema pulmonar. Ateromatosis aorto-coronaria. Dilatación ventricular izquierda. Signos de trombosis venosa crónica yugular interna y braquiocefálica izquierdas. Fractura del cuerpo esternal con signos de consolidación en evolución.